TC de tórax

Antecedentes clínicos de Ca renal izquierdo operado. Se dispone de tomografía computada de marzo de 2018 para comparar. Hallazgos. Tráquea y bronquios permeables. Nódulo traqueal posterior de 4 mm, sin variación de tamaño. Leve engrosamiento difuso de la pared bronquial. No se observa lesiones nodulares pulmonares ni áreas de condensación. No hay evidencias de derrame pleural. Corazón de tamaño normal. Calcificación valvular aórtica. Arteria pulmonar y aorta de calibre normal, con pequeñas placas de ateroma calcificadas parietales en aorta descendente. No se han agregado adenopatías en el mediastino. No se identifica lesiones óseas.

Impresión diagnóstica:
Examen sin evidencias de diseminación al tórax por su enfermedad base. Nódulo traqueal posterior, sin variación. Ateromatosis aórtica y esclerosis valvular aórtica.